Hallazgos: Vía aérea central traqueo bronquial permeable. Opacidad plana, retractil en el segmento anterior del lóbulo superior izquierdo, de menor tamaño respecto a examen previo, actualmente mide 39 x 6 mm. Opacidad focal en vidrio esmerilado (imagen 81) ha disminuido de intensidad y tamaño. Nódulo mixto en lóbulo inferior izquierdo (imagen 135), de 6 mm, ha disminuido su tamaño respecto a examen previo. Superficies pleurales y pericárdicas sin alteraciones. Corazón de tamaño normal. Grandes vasos mediastínicos de calibre normal. Se observa variante anatómica, corresponde a arteria subclavia derecha aberrante. El tronco de la arteria pulmonar mide 27 mm, aorta ascendente mide 35 mm de diámetro. No se observan linfonodos mediastínicos de más de 10 mm de diámetro. Nódulo tiroideo en región ístmica, descrito previamente. Esqueleto torácico sin lesiones óseas destructivas.
Impresión: Remisión Parcial de los focos de condensación bilaterales, la lesión cicatrizal del lóbulo superior izquierdo ha disminuido de tamaño. Nódulo tiroideo.